Informe de TC de tórax
Hallazgos: Vía aérea principal permeable. No se observa condensaciones ni nódulos de morfología sospechosa. Superficie pleural lisa, no se observa derrame. Grandes vasos mediastínicos permeables y de calibre normal. Corazón de tamaño normal, no se observa derrame pericárdico. Linfonodos hiliares y mediastínicos normales. Esqueleto torácico sin lesiones traumáticas o infiltrativas.
Impresión: Sin hallazgos patológicos.